DESCRIPCIÓN DE HALLAZGOS: Tubo traqueal en situación baja a 22 mm de la carina. Ocupación por contenido hipodenso del bronquio intermedio. Ascenso del hemidiafragma derecho. Atelectasia del lóbulo medio y del lóbulo inferior derecho y parcial del izquierdo. Foco de condensación en el segmento posterior del LSD. Enfisema pulmonar centrolobulillar leve. Imagen quística pulmonar derecha de 13 mm, posiblemente quiste enfisematoso. Derrame pleural derecho leve con componente intracisural. Corazón de tamaño normal. No se observa derrame pericardico. El tronco de la arteria pulmonar mide 37 mm, sus ramas principales también se encuentran aumentadas de calibre. Restantes grandes vasos mediastínicos de trayecto y calibre conservados. Ateromatosis calcificada aórtica No se observa adenopatías mediastínicas. Esqueleto torácico sin lesiones traumáticas ni infiltrativas evidentes. Marcapasos en región pectoral izquierda con electrodos con extremos en aurícula y ventrículo derechos.
IMPRESIÓN DIAGNÓSTICA: Foco de condensación del lóbulo superior derecho. Atelectasias completa del lóbulo medio y LID con signos de obstrucción bronquial por secreciones y atelectasia parcial del LII. Enfisema pulmonar. Derrame pleural leve derecho. Signos de hipertensión pulmonar. Ateromatosis calcificada aórtica.